TOMOGRAFÍA COMPUTADA DE TÓRAX
HALLAZGOS: El arco aórtico, aorta ascendente y descendente torácica son de calibre y trayecto normales, en especial no se identifican imágenes sugerentes de disección. Arterias coronarias derecha e izquierda permeables, de origen normal. Tronco de la arteria pulmonar de 28 mm de diámetro. Corazón de tamaño normal con adecuada relación de las cámaras. Linfonodos mediastínicos de tamaño normal. Superficies pleurales y pericardio sin alteraciones. Árbol traqueo-bronquial principal permeable. Pulmones adecuadamente insuflados, sin imágenes de condensación ni nódulos. Esqueleto torácico sin lesiones.
IMPRESIÓN: Examen sin evidencia de síndrome aórtico agudo.